TOMOGRAFÍA COMPUTADA DE TÓRAX

HALLAZGOS:
Traquea y bronquios principales permeables. Persisten nódulos sólidos bilaterales de predominio basal, sin cambios. Opacidades en vidrio esmerilado de distribución peribronquial en el LSD. Enfisema paraseptal de predominio en ambos lóbulos superiores sin variaciones significativas Áreas en vidrio esmerilado periférico de predominio basal asociado a leve reticulación y algunos quistes del espacio aéreo en esas mismas zonas. Sin cambios respecto al examen anterior. No se observa derrame pleural. Grandes vasos mediastínicos de trayecto y calibre conservado. Aorta y arterias coronarias con calcificaciones parietales. Corazón de tamaño normal. Pericardio sin alteraciones. No observo linfonodos mediastínicos ni hiliares mayores de 10mm.

IMPRESIÓN DIAGNÓSTICA:
Nódulos sólidos bilaterales, sin cambios significativos respecto a examen previo. Opacidades en vidrio esmerilado en LSD de aspecto inflamatorio. Enfisema paraseptal asociado a enfermedad pulmonar difusa con patrón DIP, sin progresión respecto a examen anterior. Ateromatosis aórtica y coronaria.